TC de tórax

Hallazgos:
Vía aérea principal permeable. Enfisema centrolobulillar bilateral. Persiste lesión cavitada en el lóbulo superior derecho de límites mal definidos, con disminución de la condensación, vidrio esmerilado adyacente y mínimo de su componente sólido; la cavidad persiste de similar tamaño. Opacidad triangular en el segmento anterior del lóbulo superior izquierdo sin cambios. No se observa derrame pleural ni neumotórax. Grandes vasos mediastínicos de calibre conservado. Corazón de tamaño normal. Linfonodos mediastínicos menores de 10 mm sin cambios. Linfonodos supraclaviculares izquierdos levemente aumentados de tamaño. Persiste colección líquida del plano muscular de la región dorsal izquierda, que impresiona de discreto menor tamaño, en este estudio no contrastado. Engrosamiento nodular suprarrenal bilateral sin variaciones. Alteraciones de la estructura ósea de la columna cervicodorsal sin cambios.

Impresión diagnóstica:
Lesión cavitada de aspecto neoplásico en el lóbulo superior derecho con leve disminución de tamaño. Enfisema pulmonar. Colección líquida plano muscular dorsal izquierdo y adenopatías regionales. Resto del estudio sin variaciones significativas.